Descripción de hallazgos:
Nódulo de 5 mm en el lóbulo superior derecho (imagen 34) y nódulo de 3 mm en el lóbulo superior izquierdo (imagen 33), sin cambios al comparar con estudio previo. No se observan nódulos sospechosos. No se observa derrame pleural. Grandes vasos mediastínicos y corazón sin cambios. Linfonodos hiliares y mediastínicos de tamaño normal. Linfonodo retrocrural levemente aumentado de tamaño, mide 9 mm. No se identifican lesiones óseas. Incidentalmente en abdomen superior se observan ganglios paraaórticos izquierdos aumentados de tamaño.

Impresión diagnóstica:
Nódulos pulmonares estables. Linfonodo retrocrural levemente aumentado de tamaño y adenopatías paraaórticas superiores izquierdas.